Informe de TC de tórax
Hallazgos: Esqueleto torácico sin lesiones agresivas. Cambios degenerativos de columna vertebral con acuñamiento del cuerpo de T11 y L1. Angulación de la cortical en el arco anterior de la 3ª costila izquierda con aspecto de fractura antigua consolidada. Tráquea y bronquios principales permeables, de calibre normal. Pulmones adecuadamente insuflados. Densidades micronodulares apicales en el LSD y anteriores en el LSI. Trazas de enfisema centrolobulillar en el LSI. Nódulo sólido de 4 mm en segmento superior del lóbulo inferior izquierdo (imagen 222). No se observa condensación, derrame pleural ni neumotórax. No se observa linfonodos mediastínicos mayores de 10 mm en el eje menor. Corazón de tamaño normal. Sin derrame pericárdico. Grandes vasos mediastínicos de trayecto y calibre normal. . Pequeños cuerpos extraños con densidad metálica en mama derecha
Impresión: Acuñamiento de T11 e imagen de aspecto secuelar en el arco anterior de la 3ª costilla izquierda. Micronódulos de aspecto inespecífico en ambos lobulos superiores. Nódulo sólido subcentimétrico en lóbulo inferior izquierdo, indeterminado. .